Informe de TC de tórax
Hallazgos: Examen técnicamente adecuado, con buena opacificación de la arteria pulmonar y sus ramas. No se observa defectos de llene en el árbol arterial pulmonar compatibles con trombos. El tronco de la arteria pulmonar mide 28 mm de diámetro. Cámaras cardiacas de tamaño conservado, con relación VD/VI < 1. Grandes vasos mediastínicos permeables, de trayecto y calibre habitual. Leve ateromatosis cálcica aórtica y de vasos supraaórticos. No se observa linfonodos mediastínicos mayores a 10 mm en su eje menor. Superficies pleurales y pericardio sin alteraciones. Arbol traqueo-bronquial principal permeable. Extensas opacidades en vidrio esmerilado difusas, que comprometen todos los lóbulos pulmonares, asociado a focos de condensación en los segmentos apicoposterior de ambos lóbulos superiores y segmentos basales posteriores de ambos lóbulos inferiores. Esqueleto torácico sin lesiones de aspecto agresivo. En los segmentos visibles del abdomen se identifica una imagen quística en el lóbulo caudado de 24 mm.
Impresión diagnóstica: Examen sin evidencia de tromboembolismo pulmonar. Extensas opacidades en vidrio esmerilado y focos de condensación multifocales difusos, hallazgos inespecíficos para neumonia COVID 19 por lo que se debe considerar este y otros diagnósticos diferenciales. Leve ateromatosis aórtica y de vasos supraaórticos. Imagen quística hepática.